Informe de TC de tórax
Hallazgos: Árbol traqueo-bronquial principal permeable. Atelectasias subsegmentarias medial del lóbulo medio, lingulares y basal antero-medial del lóbulo inferior izquierdo. No se observa imágenes de condensación ni nódulos de aspecto sospechoso. Superficies pleurales sin alteraciones, sin derrame. Pericardio fino. Corazón de tamaño normal. Grandes vasos mediastínicos de trayecto conservado. Tronco de la arteria pulmonar mide 21 mm de diámetro. Aorta ascendente mide 43 mm en el mismo plano. También hay leve dilatación del arco aórtico y de la aorta descendente. Placas de ateroma parcialmente calcificadas aorta-coronarias y de los vasos supraaórticos, con compromiso de la aorta ascendente. No se observa linfonodos mediastínicos aumentados de tamaño. Linfonodos hiliares izquierdos calcificados. Esqueleto torácico sin lesiones traumáticas ni infiltrativas. Pequeña hernia hiatal por deslizamiento. Dilatación y tortuosidad de la arteria esplénica, con calcificaciones parietales.
Impresión diagnóstica: Dilatación de la aorta ascendente. Ateromatosis aorto-coronaria y de los vasos supraaórticos. Atelectasias subsegmentarias bilaterales. Pequeña hernia hiatal por deslizamiento.